Tomografía computada de tórax
Hallazgos: Artefacto de movimiento. Vía aérea principal permeable. Tubo endotraqueal con extremo a aproximadamente 5 cm de la carina. Pulmones poco insuflados. Condensación y atelectasia parcial del lóbulo inferior izquierdo. Leve derrame pleural izquierdo. Fenómenos atelectásicos en el lóbulo inferior derecho. No se observa neumotórax. Grandes vasos mediastínicos de trayecto y calibre normales. Corazón de tamaño normal. Linfonodos mediastínicos de tamaño normal. Sonda enteral con extremo infradiafragmático. Reservorio de quimioterapia en pared torácica anterior izquierda, con catéter con extremo en tronco venoso braquiocefálico izquierdo. Catéter subclavio derecho con extremo en vena cava superior.
Impresión diagnóstica: Condensación y atelectasia del lóbulo inferior izquierdo y fenómenos atelectásicos del lóbulo inferior derecho. Leve derrame pleural izquierdo.